TC de tórax
Descripción de hallazgos: Árbol tráqueo-bronquial principal permeable. Múltiples nódulos en ambos pulmones (más de 20), la mayoría de más de 5 mm. El de mayor tamaño mide 9 mm en el LID. No se observa imágenes de condensación. Pleura sin alteraciones. Corazón de tamaño normal. Pericardio sin alteraciones. Grandes vasos mediastínicos de trayecto y calibre normal. Calcificaciones del arco aórtico. No se observa linfonodos mediastínicos aumentados de tamaño. Esqueleto sin lesiones infiltrativas.
Impresión: Múltiples nodules pulmonares bilaterales, metastásicos.